DESCRIPCIÓN DE HALLAZGOS:
Aorta ascendente, arco aórtica y aorta descendente adecuadamente contrastadas, de calibre normal, no se observan imágenes sugerentes de disección, hematomas intramurales ni placas ulceradas. Arteria pulmonar adecuadamente contrastada, en el tronco tiene 215 UH, de calibre normal. No se observan defectos de llene sugerentes de tromboembolismo pulmonar. Corazón de tamaño normal. No se observa derrame pericárdico. No se observan adenopatías mediastínicas. Traquea y bronquios principales permeables. Pulmones bien insuflados. No se observan focos de condensación ni masas pulmonares. No se observa derrame pleural.

IMPRESIÓN:
Examen sin hallazgos patológicos.